TC de tórax

Hallazgos:
Se obtuvo moderada opacificación del territorio arterial pulmonar con la inyección de contraste endovenoso. No se encontró defecto de llene hasta el nivel segmento. Corazón de tamaño normal. Arteria pulmonar de calibre conservado. Atelectasias planas en ambas bases pulmonares. En los cortes del abdomen superior muestran pequeñas lesiones focales hepáticas múltiples.

Impresión:
Sin evidencias de trombo embolismo pulmonar actual. Lesiones focales hepáticas eventualmente caracterizar con estudio complementario.